Tomografía computada de tórax

Hallazgos:
Vía aérea principal permeable. No se observa imagen de condensación ni nódulos mayores de 4 mm. No se observa derrame pleural. Grandes vasos mediastínicos de calibre y trayecto normales. Corazón de tamaño normal. Linfonodos mediastínicos de tamaño normal. Catéter venoso derecho insinuado en aurícula derecha.

Impresión:
Examen sin hallazgos patológicos.